TC de tórax

Hallazgos:
Examen técnicamente adecuado, con buena opacificación de la arteria pulmonar y sus ramas. No se observan trombos de aspecto agudo ni crónicos en las principales ramas pulmonares. En particular ya no son evidentes los defectos de llenado periférico de los segmentos basales posterior y basal lateral del lóbulo inferior derecho. Tronco de la arteria pulmonar de calibre normal, mide 25 mmm de diámetro. Cámaras cardiacas de tamaño conservado, con relación VD/VI < 1. Grandes vasos mediastínicos sin alteraciones. Leve ateromatosis aórtica que no ha variado significativamente. No se evidencia flaps de disección ni hematomas murales. No se observan linfonodos mediastínicos aumentados de tamaño. Superficies pleurales y pericardio sin alteraciones. Árbol traqueo-bronquial principal permeable. Pulmones poco insuflados, con algunas bandas atelectásicas en los segmentos basales posteriores de ambos lóbulos inferiores. No se identificaban focos de condensación ni nódulos sospechosos. Esqueleto torácico sin lesiones traumáticas ni infiltrativas evidentes. Leves cambios degenerativos discales multisegmentarios dorsales. Quiste hepático en el segmento IV de 9mm.

Impresión:
Examen sin evidencias de tromboembolía pulmonar. Leve ateromatosis aórtica.